Informe de TC de tórax
Hallazgos: Árbol traqueo-bronquial principal permeable. Bronquio traqueal vestigial accesorio del LSD, con engrosamiento leve de paredes bronquiales. Pulmones adecuadamente insuflados, sin imágenes de condensación. Pequeño focos de bronquiolitis en la língula y segmento lateral del lóbulo medio. Superficies pleurales y pericardio sin alteraciones. Corazón de tamaño normal. Grandes vasos mediastínicos de trayecto y calibre normales. Pequeñas placas de ateroma calcificadas de aorta y vasos supraaórticos. No se observan linfonodos mediastínicos aumentados de tamaño. Esqueleto torácico sin lesiones traumáticas ni sustitutivas. Incidentalmente se observa asimetría renal con riñón derecho más pequeño. Lesión nodular de 12 mm parcialmente calcificada del riñón derecho.
Impresión: Bronquio traqueal vestigial. Pequeños focos de bronquiolitis. Leve ateromatosis aórtica y de vasos supraaórticos. Asimetría renal con riñón derecho más pequeño y con una lesión nodular parcialmente calcificada.